Tomografía computada de tórax
Hallazgos: Tráquea y bronquios principales permeables. No se observa focos de condensación. Dos nódulos poligonales de 4 mm en el segmento anterior del LSD (imagen 108) y en el lóbulo medio segmento lateral (imagen 152). Nódulo paracisural poligonal de 7 mm en el segmento superior del LID, con aspecto a linfonodo intrapulmonar. No se observa nódulos sospechosos. Superficies pleurales lisas. No se observa derrame pleural. Corazón de tamaño normal. Grandes vasos del mediastino de calibre normal. Tenues calcificaciones aórticas y coronarias. No se observa adenopatías mediastínicas. Voluminosa hernia hiatal, el fondo y el cuerpo gástricos se encuentran en situación torácica. Esqueleto torácico sin lesión traumática ni destructiva.
Impresión: Hernia hiatal. Ateromatosis aórtica y coronaria.